TC de tórax
Hallazgos: tráquea y bronquios principales permeables. Pulmones bien insuflados, sin imágenes de condensación, nódulos ni otras alteraciones. Vasos del mediastino de calibre y trayecto normales, corazón de tamaño normal, no hay derrame pericárdico ni derrame pleural. No observo adenopatías mediastínicas. Timo de tamaño normal para la edad del paciente. No observo alteraciones óseas significativas.
Impresión: Sin hallazgos de significado patológico.